DESCRIPCIÓN DE HALLAZGOS: Se obtuvo adecuada representación del tronco y las ramas de la arteria pulmonar. Arteria pulmonar aumentada de calibre a nivel del tronco mide 34 mm, ramas intrapulmonares sin evidencias de trombos, áreas ocluidas ni estenóticas. Aorta torácica de calibre normal, no hay dilatación de las arterias bronquiales. Corazón de tamaño conservado, sin dilatación del ventrículo derecho. No hay derrame pleural ni derrame pericárdico. Traquea y bronquios principales permeables. Pulmones de volumen y arquitectura normal, sin alteración intersticial ni áreas de consolidación. En las imágenes de abdomen superior muestran un nódulo en la glándula suprarrenal izquierda, de baja densidad (3 UH).
IMPRESIÓN: No hay evidencia de tromboembolismo pulmonar actual. Signos de hipertensión pulmonar. Nódulo suprarrenal izquierdo sugerente de adenoma.